TC de tórax
Hallazgos: Tráquea y bronquios principales permeables. Nódulos calcificados pulmonares pequeños bilaterales, benignos. No se observa focos de condensación. Fibrosis periosteofítica basal derecha. Superficies pleurales y pericardio sin alteraciones. Corazón de tamaño aumentado, por dilatación de las cámaras izquierdas. Grandes vasos mediastínicos de calibre y trayecto conservado. No se observa adenopatías mediastínicas según criterio de tamaño. Sin lesiones óseas de carácter agresivo. Nódulos tiroideos bilaterales hipodensos. Pequeña hernia hiatal por deslizamiento.
Impresión: Sin evidencias de diseminación torácica. Dilatación de cámaras cardíacas izquierdas. Nódulos tiroideos.